Tomografía computada de tórax

Descripción de hallazgos:
Defectos de llene, algunos centrales y con leve dilatación de las ramas arteriales pulmonares, que comprometen los segmentos basal medial, basal lateral, basal posterior y apical del LID, para el segmento medial del lóbulo medio y segmento superior del LSD. También se identifica otro dudoso defecto de llene en las ramas más distales para el segmento basal posterior del LII. Árbol tráqueo-bronquial principal permeables. Han aparecido algunos nódulos pulmonares sólidos bilaterales de distribución al azar, los de mayor tamaño ubicados en la língula, de 6 mm (imagen 183) y en el segmento basal anterior del LID, de 5 mm (imagen 213). No se observa imágenes de condensación. No se identifica derrame pleural. Mínima cantidad de líquido pericárdico. Corazón de tamaño normal. Grandes vasos mediastínicos de trayecto y calibre conservados. Placas calcificadas aórticas y en vasos supraaórticos. Calcificaciones en vasos coronarios izquierdos. No se observan linfonodos mediastínicos ni axilares aumentados de tamaño. Esqueleto torácico sin evidencia de lesión traumática ni infiltrativa. Nódulos tiroideos calcificados, sin cambios. Reservorio de quimioterapia en región pectoral derecha con extremo distal insinuado en la aurícula derecha. Han aparecido múltiples lesiones focales hepáticas hipodensas, de hasta 86 mm.

Impresión diagnóstica:
Tromboembolismo pulmonar subsegmentario derecho de aspecto reciente, según lo descrito. Han aparecidos algunos nódulos pulmonares bilaterales y lesiones focales hepáticas, compatibles con compromiso secundario de primario conocido. Ateromatosis aortocoronaria vasos supraaórticos. Nódulos tiroideos, sin cambios.